Tomografía computada de tórax

Hallazgos:
Árbol traqueo-bronquial principal permeable. Opacidades posteriores bilaterales que pueden reflejar fenómenos hipoventilatorios. Bandas atelectásicas basales bilaterales. Opacidades nodulares en vidrio esmerilado de hasta 4 mm, las mayores en segmento apical del LSD, lóbulo medio y segmento apico-posterior del LSI. Superficies pleurales y pericardio sin alteraciones. Corazón de tamaño normal. Grandes vasos mediastínicos de trayecto y calibre normales. No se observan linfonodos mediastínicos aumentados de tamaño. Anterolistesis de T12. Fractura por aplastamiento con acuñamiento anterior del cuerpo vertebral del L1 con extensión posterior hacia el canal medular. Además existe fractura de la lámina derecha y de la apófisis transversa izquierda. Fractura por aplastamiento con acuñamiento anterior del cuepro vertebral de L4. Fractura no desplazada de la 7ª costilla derecha.

Impresión:
Bandas atelectásicas basales bilaterales. Opacidades nodulares en vidrio esmerilado bilaterales de naturaleza indeterminada. Anterolistesis de T12. Fractura por estallido del cuerpo vertebral del L1 con retropulsión del fragmento posterosuperior hacia el canal medular asociado a fractura de la lámina derecha y de la apófisis transversa izquierda. Fractura por aplastamiento con acuñamiento anterior del cuepro vertebral de L4. Fractura no desplazada de la 7ª costilla derecha.